TC de tórax
Hallazgos: Tráquea y bronquios principales permeables. Engrosamiento de las paredes bronquiales y dilataciones cilíndricas de bronquios segmentarios y subsegmentarios en lóbulo superior izquierdo y lóbulos inferiores. Vasos de mediastino de trayecto y calibre conservados. Tronco de la arteria pulmonar mide 29 mm. Aorta con múltiples placas calcificadas. Placas calcificadas en arterias coronarias. No se observa focos de condensación. En segmento apicoposterior de lóbulo superior izquierdo se observa nódulo sólido de bordes espiculados, que mide 15 mm de diámetro mayor y que determina retracción del parénquima adyacente, con algunas calcificaciones gruesas en su porción central y en la periferia. Otro de similar morfología en segmento lateral basal de lobulo inferior derecho que mide 14 mm de diámetro mayor, también presenta tenues calcificaciones en la periferia. Varios nódulos calcificados pulmonares bilaterales, la mayoría en relación a la vía aérea distal, benignos. Enfisema paraseptal y centrolobulillar leve. Escaso reticulo subpleural de predominio basal bilateral, sin observarse panalizacion ni bronquiectasias por traccion. No se observa derrame pleural. No se observa adenopatías mediastínicas. Corazón de tamaño normal, sin evidencias de derrame pericárdico. Esqueleto torácico sin lesiones traumáticas o destructivas. Pequeña hernia hiatal por deslizamiento. Lesiones hipodensas hepáticas de aspecto quístico. Divertículos colónicos.
Impresión: Nodulos pulmonares en LSI y LID, que pudieran ser de origen secuelar. Se sugiere controlar. Enfermedad pulmonar intersticial difusa leve. Bronquiectasias bilaterales. Leve enfisema pulmonar. Ateromatosis aortocoronaria. Hernia hiatal.